TC de tórax

Hallazgos:
Árbol traqueo-bronquial principal permeable. Traqueocele posterolateral superior derecho. No se observa imágenes de condensación ni nódulos sospechosos. Superficies pleurales y pericardio sin alteraciones. No se observa neumotórax, derrame pleural ni pericárdico. Corazón de tamaño normal. Grandes vasos mediastínicos de trayecto y calibre normales. No se observa adenopatías mediastínicas ni hiliares. Esqueleto torácico sin lesiones traumáticas ni infiltrativas evidentes.341 Leve aumento de densidad del tejido adiposo subcutáneo a la altura del sexto espacio intercostal anterior izquierdo, concordante con trayecto de arma blanca, que se extiende al tejido adiposo del mediastino anterior, próximo al ápex izquierdo, sin comprometerlo. No se observa colecciones en el trayecto.

Impresión:
Herida penetrante torácica anterior izquierda, sin complicaciones intratorácicas.